Tomografía computada de tórax
Descripción de hallazgos: Arbol traqueobronquial principal permeable. Pulmones adecuadamente insuflados, sin imágenes de condensación. Nódulos sólidos de 2 mm , uno en el segmento posterior del lóbulo superior derecho, dos en la língula y otros dos en el segmento basal posterior del lóbulo inferior izquierdo, sin cambios respecto a examen previo. No se observan nuevos nódulos. No se observa derrame pleural ni neumotórax. Linfonodos mediastínicos paratraqueales inferiores derechos e izquierdos y subaórticos sin cambios. Grandes vasos mediastínicos de trayecto y calibre normal. Corazón de tamaño normal.
Impresión: Nódulos pulmonares de naturaleza indeterminada, sin variación en tamaño.